Informe de TC de tórax

Hallazgos:
Árbol traqueo-bronquial principal permeable. Pulmones sin imágenes de condensación. Persiste nódulo del segmento lateral del LM de 13 mm sin cambios con respecto a examen previo (imagen 183). No han aparecido nuevos nódulos. Banda atelectásica subsegmentaria basal izquierda. Superficies pleurales y pericardio sin alteraciones. Corazón de tamaño normal. Aorta torácica y arteria pulmonar de calibre conservado. No se observan linfonodos mediastínicos aumentados de tamaño. Esqueleto torácico sin lesiones. Se ha instalado catéter venoso central yugular derecho con extremo distal en vena cava superior y se ha retirado el catéter venoso central yugular izquierdo.

Impresión:
Nódulo pulmonar derecho sin cambios con respecto a examen previo.